TC de tórax
Antecedentes: Dispepsia. No se cuenta con exámenes previos.
Hallazgos: Vía aérea principal permeable. No se observa focos de condensación ni nódulos pulmonares sospechosos. Opacidad pulmonar subsólida peribroncovascular en el segmento apical del lóbulo superior derecho, con leve retracción del parénquima adyacente. No se observa derrame pleural. Grandes vasos mediastínicos permeables y de calibre normal. Corazón de tamaño normal. No se observa derrame pericárdico. Escasas calcificaciones en arterias coronarias. Linfonodos mediastínicos de tamaño normal. Esqueleto torácico sin lesiones destructivas.
Impresión: Opacidad focal del lóbulo superior derecho, inespecífica, pudiera ser de origen inflamatorio. Ateromatosis coronaria.